Hallazgos: Árbol traqueo bronquial principal permeable. Condensación global del lobulo inferior izquierdo y de los segmentos basales del lobulo inferior derecho, asociada a disminución de volumen. Derrame pleural bilateral que ha aumentado levemente. Material hiperdenso en el plano pleural derecho (antecedentes de pleurodesis). Persiste un nódulo de forma irregular en el segmento apical del superior derecho, de 1 cm, sin variaciones significativas. Aorta, arteria pulmonar de calibre conservado, calcificaciones coronarias. Corazón de tamaño normal. Pericardio fino y sin derrame. Sonda enteral por esófago torácico con extremo distal dirigido hacia el abdomen. Defecto de llene parcial de la vena yugular interna derecha sugerentes de trombosis, sin cambios respecto a examen previo. Vía venosa subclavia izquierda con extremo distal en aurícula derecha. Aumento de tamaño nodular de la glándula tiroides.
Impresión diagnóstica: Derrame pleural bilateral que ha aumentado levemente en comparación a examen previo. Focos de condensación de ambos lóbulos inferiores, posiblemente atelectasia pasiva secundaria al derrame. Signos de trombosis de vena yugular interna derecha. Nódulo de lóbulo superior derecho sin cambios respecto a examen previo.